Informe de TC de tórax
Hallazgos: Aorta torácica con signos de disección que inicia inmediatamente distal a la subclavia izquierda y que se extiende hasta aorta abdominal supra mesentérica superior, en aorta descendente se aprecian dos lúmenes falsos, los que se unen conformando solo uno a distal, con pequeño trombo mural en lumen falso. El diámetro máximo de la aorta descendente no ha variado con respecto a examen previo alcanzando 4.5 cm. y el diámetro no hay variado significativamente al comparar con estudio previo. Escasa placas de ateroma en arco aortico. Troncos supraaorticos de distribución habitual sin signos de disección. Corazón de tamaño normal. No se observa derrame pleural ni pericárdico. Tráquea y bronquios permeables y de calibre conservado. Nódulo en segmento posterior del lóbulo superior derecho sin cambios. No se observa linfonodos mediastínicos aumentados de tamaño.
Impresión: Control de disección aórtica tipo B sin cambios al comparar con examen previo. Nódulo pulmonar derecho de similar tamaño que en estudio previo.